Tomografía computada de tórax

Hallazgos:
Tráquea y bronquios principales permeables. En el parénquima pulmonar no se observan focos de condensación. Pequeño nódulo en la cisura mayor derecha, que impresiona corresponder a un linfonodo intracisural de 8 mm de diámetro. Nódulo calcificado de 4 mm en el segmento basal anterior del lobulo inferior derecho. Grandes vasos de configuración y calibre normal. Ateromatosis aórtica. Corazón de tamaño normal. Aorta de calibre normal. Sus paredes se observan discretamente engrosadas (la imagen sugerente de hematoma intramural en examen previo ha disminuido). La lesión de mediastino anterior ha disminuido significativamente de tamaño, mide 2.6 x 1.6 cm, con pared de 3 mm de grosor y centro hipodenso Esta lesión se encuentra en el espesor del tejido adiposo y no invade estructuras adyacentes No se observan linfonodos mediastínicos aumentados de tamaño. En los cortes visibles del abdomen no se observan alteraciones. En la estructura ósea no se visualizan alteraciones. Hernia hiatal por deslizamiento.

Impresión:
Disminución de tamaño de la lesión nodular de mediastino anterior Hernia hiatal.